INFORME DE TC DE TÓRAX

HALLAZGOS:
Tráquea y bronquios principales permeables. Leve engrosamiento bronquial bilateral perihiliar. No se observan focos de condensación pulmonar. Nódulo pulmonar sólido de 4 mm en el segmento medial del lóbulo medio (imagen 163). Pleura y pericardio sin alteraciones. Corazón de tamaño normal. Ateromatosis coronaria. Grandes vasos mediastínicos de trayecto calibre normales. Ateromatosis aórtica de vasos supraaórticos. No se identifican linfonodos mediastínicos ni hiliares mayores de 10 mm. Esqueleto torácico sin lesiones traumáticas ni de aspecto agresivo. Lesión hipodensa hepática que ocupa gran parte el lóbulo derecho.

IMPRESIÓN DIAGNÓSTICA:
Pequeño nódulo pulmonar inespecífico. Ateromatosis aortocoronaria.